Informe de TC de tórax

Antecedentes:
Tabaquismo crónico. Obs EPOC. Se compara con tomografía de enero de 2017.

Hallazgos:
Tráquea y bronquios permeables. Leve engrosamiento bronquial bilateral. Enfisema pulmonar centrolobulillar y paraseptal en las regiones superiores, sin cambios. No se observan focos de condensación. Persiste una aumento atenuación en vidrio esmerilado bilateral menos evidente que en el estudio previo. Los pequeños nódulos pulmonares visibles previamente no presentan cambios. Miden hasta 3 mm y son inespecíficos. Superficies pleurales normales. Aorta torácica y arteria pulmonar de calibre conservado. Corazón de tamaño normal. No se observan adenopatías hiliares o mediastínicas. Estructura ósea sin lesiones destructivas o infiltrativas.

Impresión:
Enfisema pulmonar sin cambios. Signos de enfermedad pulmonar intersticial asociada al tabaco (DIP o RB-ILD), de menor magnitud que en el estudio previo. Pequeños nódulos pulmonares inespecíficos, sin cambios.